INFORME DE TC DE TÓRAX

DESCRIPCIÓN DE HALLAZGOS:
Examen muy limitado por marcado artefacto de movimiento respiratorio, que degrada la calidad de la imagen. Tráquea y bronquios fuentes permeables. Engrosamiento bilateral de las paredes bronquiales, especialmente en los lóbulos inferiores, con fenómenos de impactación mucosa. Disminución de volumen del lóbulo superior derecho, asociado a algunas bronquiectasias centrales. Bronquiectasias y bronquioloectasias por tracción y distorsión de la arquitectura pulmonar en lóbulos inferiores, y en menor medida língula del lóbulo medio. Opacidades en vidrio esmerilado en lóbulo superior izquierdo y lóbulos inferiores, asociado a algunas densidades nodulares centrolobulillares en el lóbulo inferior izquierdo. Patrón de atenuación en mosaico pulmonar bilateral, con menor número de estructuras vasculares en las áreas de menor densidad. Derrame pleural laminar bilateral. No se observa neumotórax. Grandes vasos mediastínicos de trayecto y calibre conservados, con placas de ateroma parcialmente calcificadas parietales aórticas. Aumento de tamaño de ambas aurículas. Calcificaciones en arterias coronarias. Adelgazamiento de la pared del ventrículo izquierdo en la región apical, con una imagen lineal hipodensa subendocárdica. Linfonodos mediastínicos de tamaño normal. Focos de engrosamiento pleural apical derecho y en língula.

IMPRESIÓN DIAGNÓSTICA:
Opacidades en vidrio esmerilado y densidades nodulares centrolobulillares bilaterales según lo descrito, que pueden ser de origen inflamatorio-infeccioso. Cambios cicatriciales en el lóbulo superior derecho. Signos de enfermedad de la vía aérea y bronquiolitis constrictiva. Cambios fibróticos pulmonares bilaterales. Derrame pleural laminar bilateral. Ateromatosis cálcica aórtica y de arterias coronarias. Signos de secuelas de infarto apical del ventrículo izquierdo y dilatación de ambas aurículas.